TC de tórax
Hallazgos: Árbol traqueo-bronquial principal permeable. No se observa imágenes de condensación ni nódulos pulmonares sospechosos. Superficies pleurales y pericardio sin alteraciones. Imagen nodular de 11 mm ubicada en la superficie diafragmática derecha, posiblemente corresponda a pequeña hernia con contenido adiposo. Corazón de tamaño normal. Grandes vasos mediastínicos de trayecto y calibre normales. Calcificaciones parietales en aorta y las arterias coronarias. Adenopatías paracardíaca derecha, paratraqueal inferior derecha, paraesofágica, prevasculares y en cadenas mamarias internas. Hernia hiatal, con fondo y parte del cuerpo gástrico ascendidos al tórax, está hernia contiene numerosas varices de calibre hasta 15 mm y moderada cantidad de líquido. Esqueleto torácico sin lesiones traumáticas ni infiltrativas evidentes. Tiroides aumentada de tamaño, con nódulos y calcificaciones a izquierda. Engrosamiento difuso de la pared del esófago. Signos de daño hepático crónico, con lesión hipodensa de aproximadamente 30 mm en el lóbulo izquierdo. Esplenomegalia.
Impresión: Adenopatías mediastínicas y de cadenas mamarias internas. Gran hernia hiatal con estómago ascendido al tórax, moderada cantidad de líquido y múltiples varices. Bocio. Ateromatosis aortocoronaria.